Tomografía computada de tórax

Hallazgos:
Árbol traqueo-bronquial principal permeable. Pulmones adecuadamente insuflados. No se observan focos de condensación ni nódulos sospechosos. Algunos nódulos calcificados, el de mayor tamaño en 5 mm en el lóbulo inferior izquierdo. Engrosamiento pleuroparenquimatoso apical bilateral, de aspecto cicatricial. No se observa derrame pleural. Corazón de tamaño normal. Superficie pericárdica sin alteraciones. Placas de ateromas calcificadas en arterias coronarias. Grandes vasos mediastínicos de calibre conservados. Placas ateroma calcificadas en aorta y en origen de vasos supraaórticos. No se observan linfonodos mediastínicos aumentados de tamaño. Algunos linfonodos mediastínicos parcialmente calcificados. En el esqueleto torácico no se observan lesiones óseas destructivas. Tornillo de fijación en la cabeza humeral derecha. Cambios degenerativos dorsales.

Impresión:
Examen sin evidencias de neumonía. Linfonodo mediastínico calcificado. Ateromatosis aórtica, en vasos supraaórticos y coronaria.